TC de tórax

Hallazgos:
Árbol traqueo-bronquial principal permeable. Moderado a severo derrame pleural derecho loculado, asociado a imágenes densas heterogéneas parietales compatibles con restos hemáticos. Esta ocupación pleural determina una atelectasia pasiva parcial de los lóbulos superior y medio y casi completa del lóbulo inferior derecho. Tubo pleural ingresando por la pared torácica lateral derecha, con extremo distal en cavidad pleural anterior, a nivel del lóbulo medio, no contactando con la colección ya descrita. Superficie pleural izquierda sin alteraciones. Corazón de tamaño normal. Pericardio sin alteraciones. Grandes vasos mediastínicos de trayecto y calibre conservado. No se identifican linfonodos mediastínicos aumentados de tamaño. Esqueleto torácico sin lesiones destructivas. Tiroides aumentada de tamaño, sin cambios. Leve enfisema subcutáneo en la pared torácica lateral derecha.

Impresión:
Moderado a severo derrame pleural loculado con contenido hemático, asociado a atelectasia pasiva parcial del lóbulo superior derecho y lóbulo medio y casi total del lóbulo inferior derecho. Tubo pleural derecho mal posicionado.